Tomografía computada de tórax

Hallazgos:
Tubo traqueal bien posicionado. Tráquea y bronquios permeables, de calibre normal. Condensación en ambos lóbulos inferiores de similar cuantía que estudio anterior. Derrame pleural bilateral leve, simétrico, sin engrosamiento parietal evidente. Opacidades en vidrio esmerilado de distribución peribronquial y periférica en ambos lóbulos superiores y lóbulo medio. Grandes vasos de trayecto y calibre conservado. Corazón de tamaño normal. Pericardio sin alteraciones. Linfonodos hiliares y mediastínicos de tamaño normal.

Impresión:
Condensación en ambos lóbulos inferiores sin cambios. Derrame pleural bilateral. La opacidad en vidrio esmerilado puede estar en contexto de una respuesta pulmonar inespecífica a una injuria multifactorial. Un compromiso infeccioso parece menos probable dado el cuadro clínico.